TC DE TÓRAX
DESCRIPCIÓN DE HALLAZGOS: Árbol tráqueo-bronquial principal permeable. Grandes vasos mediastínicos de trayecto y calibre normal. Calcificaciones parietales aorticas. Pulmones bien insuflados, sin sombras de condensación. Dos nódulos pulmonares de 3,2 mm de diámetro en el segmento apicoposterior del LSI Nódulo de 2,3 mm en el segmento anterior del LSI. Nódulo de 9,6 mm en el segmento lingular inferior. Nódulo de 4 mm en el segmento basal anteromedial del LII. Nodulo de 3,6 mm en el segmento basal lateral del LII. Nódulo de 4,8 mm en el segmento basal laterl del LII. Nódulo de 4 mm en el segmento basal laterl del mismo lobulo. Dos nódulos de de 3,4 mm y 4,3 mm en el segmento superior del LID. Nodulo de 8,9 mm subpleural en el segmento basal posterior del mismo lóbulo. Nodulo de 5 mm en el segmento basal anterior del LID. No se observa derrame pleural. No se observa linfonodos mediastínicos aumentados de tamaño. Pequeñas hernias diafragmaticas posteriores, con contenido adiposo. Corazón de tamaño normal. Calcificaciones en arterias coronarias.
IMPRESIÓN: Numerosos nódulos pulmonares subcentimetricos, de naturaleza indeterminada. Ateromatosis calcica aortica y coronaria.